Tomografía computada de tórax

Descripción de hallazgos:
Árbol tráqueo-bronquial principal permeable. Engrosamiento bronquial bilateral moderado. Grandes vasos mediastínicos de trayecto y calibre normal. En el aspecto posterior de ambas bases pulmonares se observan zonas periféricas en vidrio esmerilado y leve condensación subpleural, que impresionan corresponder a fenómenos hipoventilatorios No se observa derrame pleural. Pequeño nódulo de 3 mm. en el lóbulo medio del pulmón y otro de 3 mm en el segmento anterior del LSD. A izquierda se observan tenues opacidades nodulares pequeñas. Adenopatía paratraqueal de 11 mm. de diámetro menor. Corazón de tamaño normal.

Impresión:
Engrosamiento bronquial difuso que puede ser secundario a edema o compromiso inflamatorio. Adenopatía paratraqueal aislada. Pequeños nódulos pulmonares derechos de naturaleza indeterminada.